Informe de TC de tórax
Hallazgos: Árbol traquebronqueal permeable. Múltiples nódulos pulmonares. El mayor, nódulo solido ovalado, que contacta la pleura, mide 28 mm, se ubica en LSI (imagen 138), con retracción y engrosamiento pleural adyacente. Su contorno se observa bien delimitado y su estructura heterogénea con áreas de baja densidad que puede corresponder a necrosis. En estudios previos este nódulo era de leve mayor tamaño (30 mm). Además se visualizan otros nódulos pequeños, algunos de los cuales corresponden a impactaciones mucosas. Disminución de volumen en el lóbulo inferior izquierdo y banda parenquimatosa basal izquierda. No observo focos de condensación. Derrame pleural izquierdo de escasa cuantía, asociado a algunos engrosamientos pleurales, no calcificados. Adenopatías hiliares bilaterales con finas calcificaciones, de mayor tamaño a derecha, similares a los estudios previos. Corazón de tamaño normal. Grandes vasos mediastínicos de calibre y trayecto normal. Calcificaciones parietales aorticas y coronarias. Esqueleto torácico sin lesiones de aspecto agresivo. Quistes renales.
Impresión diagnóstica: Disminución significativa del derrame pleural izquierdo. Nódulo pulmonar superior izquierdo de leve menor tamaño que en estudios anteriores. Adenopatías hiliares sin cambios significativos.